Tomografía computada de tórax
Hallazgos: Árbol traqueo-bronquial principal permeable. Pulmones sin imágenes de condensación ni nódulos de aspecto sospechoso. Pequeño engrosamiento pleural de 10 mm con calcificación central en el segmento superior del LII, inespecífico, de aspecto no agresivo. No se observa derrame pleural. Cisura accesoria en el LSI, como variante anatómica. Superficie pericárdica sin alteraciones. Corazón de tamaño normal. Grandes vasos mediastínicos de trayecto calibre normal. El tronco de la arteria pulmonar mide 24 mm. No se identifican linfonodos mediastínicos aumentados de tamaño. Foco de enostosis en el pedículo izquierdo D2 de 20 mm. No se observan lesiones óseas de aspecto agresivo. Secuela de fractura del segundo arco costal derecho.
Impresión: Estudio sin hallazgos de significado patológico.